Hallazgos: Adecuado contraste a nivel arteria pulmonar y ramas segmentarias. No se observan defectos de llene sugerentes de trombos. Arteria pulmonar a nivel de la bifurcación de calibre normal, mide 22 mm. Cámaras cardiacas de tamaño conservado, sin desviación de septo y con relación VD/VI menor a 1. Prótesis valvular aórtica. Aorta ascendente dilatada a 4,2 cm. con placas de ateroma calcificadas parietales y en troncos supraaórticos. Calcificaciones de arterias coronarias. Árbol tráqueo-bronquial principal permeable. Pulmones bien insuflados, sin imágenes de condensación. Numerosos nódulos pulmonares sólidos bilaterales de hasta 6 mm y subpleurales de hasta 8 mm. Nódulo con broncograma aéreo de 6 mm en el segmento ápicoposterior del lóbulo superior izquierdo. Tenues opacidades en vidrio esmerilado difusas bilaterales, de predominio en lóbulos inferiores, asociadas a algunas áreas de engrosamiento septal basal. No se observa derrame pleural. No se observa linfonodos mediastínicos aumentados de tamaño. Suturas metálicas de esternotomía continuas.
Impresión diagnóstica: Examen sin evidencias de tromboembolismo pulmonar. Numerosos nódulos pulmonares bilaterales. Dilatación de aorta ascendente. Ateromatosis cálcica de aorta, troncos supraaórticos y arterias coronarias.